TOMOGRAFÍA COMPUTADA DE TÓRAX

HALLAZGOS:
Árbol traqueo-bronquial principal permeable. Engrosamiento de paredes bronquiales bilateral. Opacidades nodulares en vidrio esmerilado bilaterales de predominio en los lóbulos superiores. Pequeñas tenues opacidades nodulares en vidrio esmerilado asociadas a micronódulos de distribución aleatoria, algunos con patrón en árbol en brote, de predominio en ambos lóbulos superiores. Nódulos pulmonares sólidos de aproximadamente 5 mm, ubicados en el segmento superior del lóbulo inferior izquierdo (imagen 97, 100 y 122) y otro subpleural en el segmento lateral del lóbulo medio (imagen 189). Enfisema centrolobulillar leve. Leve-moderado derrame pleural izquierdo, asociado a atelectasias pasivas subyacentes. Corazón de tamaño normal. No se identifica derrame pericárdico. Grandes vasos mediastínicos de trayecto y calibre normales. No se observan linfonodos mediastínicos ni axilares aumentados de tamaño. Esqueleto torácico sin lesiones infiltrativas ni traumáticas.

IMPRESIÓN:
Leve-moderado derrame pleural izquierdo. Signos de bronquiolitis respiratoria. Pequeños nódulos pulmonares inespecíficos. Leve enfisema pulmonar.